ANTECEDENTES CLÍNICOS: Neoplasia de mama. Quimio y radioterapia preoperatoria. Etapificación.
HALLAZGOS: Tráquea y bronquios permeables. Parénquima: Sin focos de condensación o nódulos sospechosos. Pleural normal. Aorta de trayecto y calibre conservado. Arteria pulmonar de calibre normal. Vía venosa en vena cava superior. Corazón normal. Linfonodos hiliares y mediastínicos de tamaño normal. Estructura ósea sin lesiones. Pared torácica. Aumento de volumen en la mama derecha y engrosamiento del plano cutáneo, sin lesiones nodulares definidas.
IMPRESIÓN: Sin evidencia de diseminación torácica.